Hallazgos:
Árbol traqueo bronquial principal permeable. Pulmones adecuadamente insuflados, sin focos de condensación. Nódulo cavitado en segmento superior de LII de 3 mm (Img 65). Nodulo irregular de 3 mm en LID (img 94). Se observan múltiples nódulos calcificados menores de 5 mm. Superficies pleurales y pericardio sin alteraciones. Corazón de tamaño normal. Grandes vasos mediastínicos de trayecto y calibre normales. No se observan linfonodos mediastínicos aumentados de tamaño en este estudio sin contraste. Esqueleto torácico sin lesiones de aspecto agresivo.

Impresión:
Nódulos pulmonares, uno de ellos cavitado, de naturaleza indeterminada.